Informe de TC de tórax

Hallazgos:
Traquea y bronquios permeables, de calibre conservado. Parénquima pulmonar de estructura normal. Bandas lineales de aspecto atelectásico subsegmentario basal bilateral. Tenue reticulado basal posterior, de aspecto hipoventilatorio. No se observan focos de condensación ni nódulos pulmonares. Grandes vasos de trayecto y calibre conservado. Arteriosclerosis aórtica y de arterias coronarios. Cambios post cirugía revascularización miocárdica. Corazón de tamaño normal. Pericardio sin alteraciones. Linfonodos hiliares y mediastínicos normales. Quistes renales izquierdos.

Impresión:
Examen sin evidencias de neoplasia pulmonar. Bandas atelectásicas basales bilaterales. Arterioesclerosis aórtica y de arterias coronarias.